TOMOGRAFÍA COMPUTADA DE TÓRAX

HALLAZGOS:
Se logra adecuado contraste a nivel de arteria pulmonar y ramas segmentarias. No se observa defectos de llene sugerentes de trombos. Arteria pulmonar a nivel de la bifurcación de calibre normal. Cámaras cardiacas de tamaño normal, sin desviación del septo y con relación VD/VI menor a 1. Tubo traqueal bien posicionado, con extremo distal a 37 mm de la carina.. Bronquios principales y bronquios segmentarios permeables. Persiste patrón de relleno alveolar multifocal, que compromete la totalidad de ambos lóbulos inferiores, actualmente las opacidades en vidrio esmerilado se han hecho más confluentes en los lóbulos superiores y lóbulo medio. Persiste disminución de volumen del lóbulo inferior izquierdo, con bronquios permeables. Derrame pleural izquierdo, de leve mayor cuantía que en estudio previo. Re gresión significativa del derrame pleural a derecha. Han progresado las opacidades en vidrio esmerilado parcheadas de ambos lóbulos superiores, haciéndose actualmente más confluentes. Bullas subpleurales en ambos vértices pulmonares, sin cambios. Vía venosa yugular derecha con extremo distal en vena cava superior, sin cambios de posición. Sonda enteral por esófago torácico con extremo distal dirigido hacia abdomen. No observo neumotórax ni neumomediastino. El corazón y los grandes vasos son de calibre y trayecto normales. Linfonodos mediastínicos paratraqueales y subcarinales no confluentes levemente aumentados de tamaño, sin cambios. Nódulos tiroideos bilaterales.

IMPRESIÓN:
Examen sin evidencia de tromboembolismo pulmonar. Extenso compromiso alveolar multifocal, que ha progresado con respecto a estudio previo. Derrame pleural izquierdo, de leve mayor cuantía que en estudio previo. Regresión significativa del derrame pleural derecho. Adenopatías mediastínicas, sin cambios.